TC de tórax

Descripción de hallazgos:
Vía aérea principal permeable. No se observa imágenes de condensación. Nódulo de 4 mm en el segmento basal lateral del lóbulo inferior izquierdo, sin cambios. No se observa derrame pleural ni neumotórax. Grandes vasos mediastínicos de trayecto y calibre normales, con algunas placas de ateromas calcificadas parietales aórticas. Corazón de tamaño normal. No se observa Linfonodos mediastínicos ni hiliares mayores de 10 mm. Lesión lítica en el cuarto arco costal derecho y novena vertebra dorsal. Reservorio de quimioterapia en pared torácica izquierda con catéter con extremo en codo venoso braquio cefálico derecho.

Impresión:
Pequeño nódulo pulmonar izquierdo de naturaleza indeterminada, sin cambios. Lesión litica de la cuarta costilla derecha, compatible con metástasis.